TOMOGRAFÍA COMPUTADA DE TÓRAX

HALLAZGOS:
Árbol traqueo-bronquial principal permeable. Patrón micronodular de distribución al azar que compromete principalmente la regiones medias con respecto de los ápices y el parénquima adyacente a los senos costofrénicos. Estos nódulos miden entre 1 y 3 mm, la mayoría de ellos de contornos parcialmente bien definidos, sin calcificaciones. Adyacente a la cisura mayor se identifica un nódulo de mayor tamaño, de 5 mm, homogéneo (Imagen 157). No se observan focos de condensación o derrame pleural. Aorta torácica y arteria pulmonar de calibre conservado. Corazón de tamaño normal. Linfonodos hiliares y mediastínicos de tamaño normal, sin calcificaciones. Estructura ósea sin lesiones destructivas o infiltrativas. Lesiones focales hepáticas sólidas como hallazgo incidental, de hasta 4,9 cm.

IMPRESIÓN:
Patrón micronodular con distribución difusa que plantea el diagnóstico de una enfermedad granulomatosa. Un compromiso infeccioso subagudo o neoplásico parece menos probable. Lesiones focales hepáticas.